Tomografía computada de tórax

Hallazgos:
Se logra adecuado contraste a nivel de arteria pulmonar y ramas segmentarias. No se observa defectos de llene sugerentes de trombo. Arteria pulmonar a nivel de la bifurcación de calibre normal. Resto de grandes vasos mediastínicos de trayecto y calibre normal. Cámaras cardiacas de tamaño normal, sin desviación de septo y con relación VD/VI menor a 1. Arbol tráqueo-bronquial principal permeable. Pulmones bien insuflados, sin imágenes de condensación. Ha disminuido de tamaño la opacidad de base pleural del segmento basal lateral de LII, actualmente mide 6 mm, compatible con infarto pulmonar. Nódulo sólido de 3 mm en el segmento basa lateral del LID. (imagen 195), sin cambios Banda atelectásica basal izquierda. No se observa derrame pleural. No se observa linfonodos mediastínicos aumentados de tamaño.

Impresión diagnóstica:
Sin evidencias de trombo. Resolución del foco de infarto pulmonar del LII. Nódulo pulmonar derecho de naturaleza indeterminada.